Hallazgos:
Vía aérea principal permeable. Leve engrosamiento bronquial difuso. Pulmones sin imágenes de condensaciones ni nódulos sospechosos. Superficies pleurales y pericardio sin alteraciones. Grandes vasos mediastínicos de calibre conservado. Corazón de tamaño normal. No se observa linfonodos mediastínicos aumentados de tamaño. No se observa lesiones óseas destructivas en el esqueleto torácico.

Impresión:
Sin hallazgos patológicos.